Tomografía computada de tórax

Descripción de hallazgos:
Examen con importante artefacto de movimiento, en estas condiciones; Árbol traqueobronquial principal permeable. Enfisema paraseptal leve y centrolobulillar destructivo bilateral, mayor en los lóbulos superiores y LII. Extensa condensación en LII y otros de menor tamaño en LM y LID. No se identifican nódulos sospechosos. No se observa derrame pleural ni neumotórax. Corazón de tamaño normal. Calcificaciones coronarias. No se observa derrame pericárdico. El tronco de la arteria pulmonar mide 20 mm. Las arterias pulmonares centrales se observan dilatadas , rama derecha 24 mm, rama izquierda 23 mm Ateromatosis cálcica del arco aórtico y aorta descendente. Imagen sospechosa de lesión lítica en la segunda costilla derecha. Dilatación esofágica.

Impresión:
Imágenes compatibles con neumonía multifocal. Enfisema pulmonar. Dilatación de arterias pulmonares centrales. Imagen sospechosa de lesión lítica costal. Ateromatosis aortocoronaria. Dilatación esofágica.